Informe de TC de tórax
Descripción de hallazgos: Examen técnicamente adecuado con buena opacificación de la arteria pulmonar y sus ramas. Artefacto de movimiento en bases en ventana pulmonar. No se observa defectos de llene sugerentes de trombos. Tronco de la arteria pulmonar mide 27 mm. Grandes vasos mediastínicos de trayecto y calibre normal. Placas de ateroma calcificadas en arco aórtico. Dilatación del VD con rectificación del septum IV. No se observa derrame pericárdico. Superficies pleurales sin alteraciones. Adenopatías paratraqueales e hiliares derechas de hasta 11 mm. Vía aérea central permeable. Focos de condensación periféricos y peribroncovasculares de predominio en lóbulos inferiores, que determinan disminución de volumen y leve distorsión de la arquitectura, a derecha con áreas de respeto subpleural. Algunas bandas parenquimatosas subpleurales. Pequeños focos parcheados en vidrio esmerilado en segmentos medios y superiores. Disminución de la densidad hepática. No se observa lesiones óseas de aspecto agresivo.
Impresión: Sin evidencia de tromboembolismo pulmonar. Signos de sobrecarga derecha con dilatación del VD. Hallazgos pulmonares concordantes con neumonía por COVID-19 en evolución, con focos de condensación con algunas características imagenológicas descritas en neumonía organizada. Adenopatías mediastínicas e hiliares, de aspecto reactivo. Ateromatosis aórtica. Esteatosis hepática.